Informe de TC de tórax
Descripción de hallazgos: Árbol traqueo-bronquial principal permeable. Leve engrosamiento bronquial. No identifico focos de condensación ni nódulos sospechosos. Persisten sin cambios significativos el tenue vidrio esmerilado bilateral basal. Enfisema pulmonar paraseptal sustancial de similar cuantía. No se observa derrame pleural. Varios nódulos subpleurales y en los planos cisurales del pulmón derecho, inespecíficos, que han permanecido estables respecto a estudio previo. Corazón de tamaño normal. Leve cantidad de líquido pericárdico. Grandes vasos mediastínicos de calibre y trayecto conservados. Han aparecido adenopatías hiliares derechas de hasta 15 mm y una cervical inferior izquierda de 11 mm. No se observa linfonodos mediastínicos aumentados de tamaño. Focos escleróticos en el segmento lateral de la octava costilla izquierda y del cuerpo vertebral D12, similares a estudio previo. No se observa fracturas. Espondilosis dorsal multisegmentaria.
Impresión diagnóstica: Focos escleróticos costal izquierdo y de un cuerpo vertebral dorsal sugerentes de diseminación secundaria. Adenopatías hiliares derechas y cervical izquierda. Enfisema pulmonar con alteración pulmonar intersticial leve, sin cambios.